INFORME DE TC DE TÓRAX

HALLAZGOS:
Tráquea y bronquios principales permeables. No se observa focos de condensación. Los nódulos pulmonares del lóbulo superior derecho, lóbulo inferior izquierdo y lóbulo inferior derecho no han cambiado de tamaño. Otros nódulos de menor tamaño, sin cambios significativos. No se identifica nuevos nódulos pulmonares. Corazón de tamaño normal. Grandes vasos mediastínicos permeables. Aumento de calibre del tronco de la arteria pulmonar hasta 30 mm. Pleura y pericardio sin alteraciones. Linfonodos mediastínicos e hiliares de tamaño normal. Catéter venoso con reservorio subcutáneo en hemitórax superior izquierdo y extremo distal insinuado en vena cava superior. Sin lesiones óseas destructivas.

IMPRESIÓN DIAGNÓSTICA:
Nódulos pulmonares sin cambios significativos en relación a estudio previo.